TC de tórax

Hallazgos:
Árbol tráqueo-bronquial principal permeable. Leve enfisema paraseptal bi apical. Grandes vasos mediastínicos de trayecto y calibre normal, con algunas placas de ateroma calcificadas en arco aórtico y vasos supra aórticos. Se observa dos nódulos calcificados de 3 mm. en el segmento anterior del lóbulo superior izquierdo. Nódulo cisural izquierdo de 2 mm. Nódulo de 3 mm. en segmento basal lateral del lóbulo inferior izquierdo. Densidades lineales bi basales, de aspecto atelectasico. No se observa derrame pleural. No se observa linfonodos mediastínicos aumentados de tamaño. Corazón de tamaño normal. Leve derrame pericardico. Vía venosa central con su extremo distal en vena cava superior. Incidentalmente en cortes abdominales se observa colelitiasis, y lesiones hipodensas renales derechas, de aspecto quistico.

Impresión diagnóstica:
Nódulos cisural y basal lateral izquierdo, de naturaleza indeterminada. Densidades lineales bi basales, de aspecto atelectásico. Enfisema paraseptal. Leve derrame pericárdico. Ateromatosis cálcica aórtica y de vasos supra aórticos. Colelitiasis.